TC DE TÓRAX
HALLAZGOS: Árbol traqueo-bronquial principal permeable. Parénquima pulmonar sin imágenes de condensación, ni nódulos sospechosos. Superficie pleural y pericardio sin alteraciones. Corazón de tamaño normal. Grandes vasos mediastínicos de trayecto y calibre normales. Linfonodos mediastínicos y axilares de tamaño conservado. No se observan lesiones óseas traumáticas ni destructivas. Cambios degenerativos de la columna de predominio dorsal medio. Cambios postquirúrgicos en el aspecto inferior de la mama derecha, caracterizados por aumento de densidad lineal en el espesor subcutáneo. Catéter venoso con reservorio en cuadrante superior derecho del tórax con extremo en vena cava superior.
IMPRESIÓN: Estudio sin evidencia de diseminación torácica de primario conocido.